Hallazgos:
Tráquea y bronquios principales permeables. Pequeña imagen nodular de 3 mm en el origen del bronquio fuente derecho, que pudiera corresponder a impactación mucosa. Pulmones hipoinsuflados. Leve derrame pleural bilateral mayor a izquierda. A derecha tiene un leve aumento y a izquierda Impresiona de leve menor cuantía que en examen del 13 de agosto del 2013. Condensación y atelectasia parcial de los lóbulos inferiores que también presentan leve disminución al comparar con examen previo en el lado izquierdo. No se observa neumotórax en este control. Grandes vasos mediastínicos de trayecto y calibre normales. Tronco de la arteria pulmonar mide 28 mm. Corazón de tamaño conservado. Linfonodos mediastínicos e hiliares de tamaño normal. Algunos linfonodos cervicales levemente aumentados de tamaño.

Impresión diagnóstica:
Derrame pleural bilateral de leve mayor cuantía a derecha y leve disminución a izquierda. Condensación y atelectasia parcial de los lóbulos inferiores asociado al derrame.